TOMOGRAFÍA COMPUTADA DE TÓRAX

HALLAZGOS:
Examen técnicamente adecuado, con buena opacificación de la arteria pulmonar y sus ramas. No se observan defectos de llene en el árbol arterial pulmonar compatibles con trombos. Tronco de la arteria pulmonar de 28 mm de diámetro, cambios. Cardiomegalia a expensas del VI, con relación VD/VI < 1. Ateromatosis coronaria. Grandes vasos mediastínicos sin alteraciones. Ateromatosis aórtica y de vasos supraaórticos. Persiste de similar magnitud el moderado derrame pleural derecho. Árbol traqueo-bronquial principal permeable. Persisten sin cambios significativos el leve engrosamiento septal y del intersticio axial, más acentuado hacia las bases, de aspecto congestivo y los focos de condensación pseudonodulares en el segmento basal anterior del LID del segmento superior del LII. Resto del estudio sin variaciones.

IMPRESIÓN:
Examen sin evidencias de tromboembolismo pulmonar. Signos de congestión pulmonar, sin cambios. Moderado derrame pleural derecho, sin variaciones. Patrón atípico para COVID-19. Cardiomegalia. Resto del estudio sin cambios significativos.